Informe de TC de tórax
Descripción de hallazgos: La masa de adenopatías mediastínicas anterior ha disminuido de tamaño. El conglomerado mayor medía aproximadamente 3.5 x 1.5 cm., actualmente mide 3 x 1,2 cm . También han disminuido de tamaño los linfonodos mediastínicos paratraqueales derechos. Uno superior que medía 1,7 cm ha desaparecido ; uno inferior de 1,2 cm actualmente mide 0,9 cm. Disminución de tamaño de las adenopatias axilares. El árbol tráqueo bronquial principal se observa permeable. Insuflación pulmonar adecuada. No se observa opacidades pulmonares de aspecto patológico. Cámaras cardíacas de tamaño normal. No se observa derrame pericardico.